Hallazgos: Reservorio en hemitórax anterior derecho, con extremo de catéter en aurícula derecha. Árbol traqueo-bronquial principal permeable. Nódulos sólidos en el lóbulo medio de 3 mm (imagen 197) y 2 mm (imagen 143), sin cambios. No han aparecido nodulos nuevos. Superficie pleural lisa. No se observan linfonodos mediastínicos ni hiliares mayores de 10 mm. Esqueleto torácico sin lesiones traumáticas ni destructivas. El resto del estudio no evidencia nuevos hallazgos significativos que consignar.
Impresión: Examen sin hallazgos sugerentes de compromiso metastásico de primario conocido.